Hallazgos: Árbol traqueo-bronquial principal permeable. No observo imágenes de condensación ni nódulos mayores de 5 mm. Tenues opacidades en vidrio esmerilado peribroncovasculares en el segmento basal posterior del lóbulo inferior derecho. Superficies pleurales y pericardio sin alteraciones. Corazón de tamaño normal. Grandes vasos mediastínicos de trayecto y calibre conservado. No se observa linfonodos mediastínicos aumentados de tamaño. Esqueleto torácico sin lesiones. En las porciones visibles del abdomen se observa litiasis vesicular y disminución difusa de la densidad hepática. Pequeña hernia diafragmática posterior izquierda con contenido adiposo. Hallazgos: Tenue foco de vidrio esmerilado en el lóbulo inferior derecho, que puede ser de origen inflamatorio. Colelitiasis. Esteatosis hepática difusa.